Tomografía computada de tórax
Descripción de hallazgos: Árbol traqueo-bronquial principal permeables. Leve enfisema centrolobulillar y múltiples quistes enfisematosos pulmonares bilaterales de hasta 16 mm, ubicado en el segmento basal anterior izquierdo Opacidades pleuroapicales y opacidades reticulares subpleurales de predominio apical No se observan imágenes de condensación ni nódulos de aspecto sospechosos. No se observa derrame pleural. Corazón de tamaño normal. No se observa derrame pericárdico. Grandes vasos mediastínicos de calibre conservado. Leve ateromatosis aórtica. No se observan linfonodos mediastínicos aumentado de tamaño. Esqueleto torácico sin evidencia de lesiones óseas traumáticas ni destructivas. En el espesor del músculo trapecio izquierdo, se identifica una lesión ovalada, de densidad grasa, de bordes bien definidos, homogénea que mide 61 x 53 x 27 mm en sus ejes transverso, anteroposterior y cefalocaudal respectivamente. No se identifican septos que realzan en su interior. Nefrolitiasis no obstructiva derecha, de 5,5 mm. Diminución difusa de la densidad hepática.
Impresión diagnóstica: Enfisema pulmonar. Lesión de estirpe lipomatosa en el espesor del músculo trapecio izquierdo.